Informe de TC de tórax
Hallazgos: Árbol traqueo-bronquial principal permeable. Pulmones adecuadamente insuflados, sin imágenes de condensación. Persiste estable en tamaño el nódulo de la cisura menor, mide 6 mm. No han aparecido nódulos de aspecto sospechoso. No se observa derrame pleural ni neumotórax Corazón de tamaño normal. Pericardio sin alteraciones. Grandes vasos mediastínicos de trayecto y calibre normales. No se observan adenopatías hiliares o mediastínicas. Estructura ósea sin lesiones destructivas o infiltrativas evidentes. Catéter con reservorio en región pectoral derecho con extremo distal en vena cava superior.
Impresión diagnóstica: Examen sin evidencia de diseminación torácica de primario conocido.